INFORME DE TC DE TÓRAX

HALLAZGOS:
Tráquea y bronquios principales permeables. Pulmones sin imágenes de condensación. No se identifican nódulos pulmonares de aspecto sospechoso. Superficies pleurales sin alteraciones. Corazón de tamaño normal, no se identifica derrame pericárdico. Grandes vasos mediastínicos de calibre conservados. No se observan linfonodos mediastínicos aumentados de tamaño. Esqueleto tóracico sin lesiones traumáticas ni infiltrativas evidentes. Nódulo tiroideo derecho hipodenso, que mide aproximadamente 6 mm.

IMPRESIÓN DIAGNÓSTICA:
Nódulo tiroideo.